Informe de TC de tórax

Descripción de hallazgos:
Tráquea y bronquios principales permeables de calibre normal. Parénquima pulmonar de estructura normal sin focos de condensación evidentes. Los pequeños granulomas calcificados y pequeños nódulos menores de 5 mm no presentan cambios al comparar con estudio previo. No se observa derrame pleural. Grandes vasos de trayecto normal. El tronco de la arteria pulmonar mide 28 mm., siendo de diámetro normal. Corazón de tamaño normal. Pericardio sin alteraciones. Linfonodo mediastínicos, hiliares y parietales normales.

Impresión:
Nódulos pulmonares sin cambios l comparar con estudio previo.